HALLAZGOS: Se obtuvo buena representación de la aorta con la inyección de contraste. El anillo y porción sinusal de la aorta ascendente son de calibre normal, a nivel de la unión sino-tubular y aorta ascendente proximal hay una dilatación que alcanza 4.8 cm de diámetro, y que se extiende hasta el inicio del arco aórtico. El arco aórtico es de calibre normal, normal emergencia de los troncos supraaórticos. Aorta descendente de calibre normal, alcanzando 2.6 cm. Hay calcificaciones moderadazas a nivel del plano valvular aórtico. Corazón de tamaño normal. No hay alteraciones pericárdicas. No observo alteraciones del parénquima pulmonar. El esófago torácico es de características tomográficas normales.
IMPRESIÓN: Ectasia de la aorta ascendente. Signos de esclerosis valvular aórtica.